TC DE TÓRAX

HALLAZGOS:
Tráquea permeable. Derrame pleural severo bilateral, asociado a atelectasia pasiva de ambos lóbulos inferiores. Pericardio sin alteraciones. Corazón de tamaño normal. Grandes vasos mediastínicos de trayecto y calibre normales. Catéter subclavio izquierdo con su extremo en la aurícula derecha. Se observan linfonodos mediastínicos aumentados de tamaño de hasta 11 mm en su diámetro mayor. Prótesis mamarias. Moderada cantidad de líquido peritoneal en los cortes visibles del abdomen. Esqueleto torácico sin lesiones traumáticas ni infiltrativas evidentes.

IMPRESIÓN:
Severo derrame pleural bilateral asociado a atelectasia de ambos lóbulos inferiores.